TC de tórax

Hallazgos:
Examen técnicamente adecuado, con buena opacificación de la arteria pulmonar y sus ramas. Defecto de llene central en la arteria del lóbulo inferior derecho con extensión a ramas segmentarias superior, basal medial y basal anterior compatibles con trombos agudos. Se identifica más un pequeño trombo subsegmentario a nivel del segmento anterior del lóbulo superior izquierdo. Tronco de la arteria pulmonar de 30 mm de diámetro. Cámaras cardiacas de tamaño conservado, con relación VD/VI mayor a 1. Resto de grandes vasos mediastínicos sin alteraciones. No se observan linfonodos mediastínicos aumentados de tamaño. Superficies pleurales y pericardio sin alteraciones. Árbol traqueo-bronquial principal permeable. Pulmones adecuadamente insuflados, sin imágenes de condensación ni nódulos. Esqueleto torácico sin lesiones traumáticas ni infiltrativas evidentes.

Impresión diagnóstica:
Hallazgos compatibles con tromboembolismo pulmonar de aspecto agudo bilateral según lo descrito con signos de sobrecarga de cavidades derechas.